TC DE TÓRAX
HALLAZGOS: Árbol traqueo-bronquial principal permeable. No se identifican imágenes de condensación ni nódulos pulmonares de aspecto sospechoso. Pequeño nódulo parcialmente calcificado en lóbulo inferior izquierdo de 4 mm (imagen 181), probablemente benigno. Superficies pleurales y pericardio sin alteraciones. Grandes vasos mediastínicos de calibre y trayecto conservados. Corazón de tamaño normal. No se identifican linfonodos mediastínicos aumentados de tamaño. Esqueleto torácico sin lesiones agresivas evidentes. En segmentos visualizados del abdomen se identifica una imagen focal hepática hipervascular de aproximadamente 20 mm en segmento VII - VIII.
IMPRESIÓN: Estudio torácico sin hallazgos patológicos. Lesión focal hepática hipervascular, no caracterizable en este estudio no dirigido.